TC de tórax
Hallazgos: Los nódulos pulmonares en control no presentan cambios. En particular el nódulo sólido del segmento apicoposterior del lóbulo superior izquierdo mide 5 mm de diámetro. Tráquea y bronquios principales permeables. Corazón de tamaño normal. Pericardio fino. Aorta de trayecto y calibre normales. Leve dilatación del tronco de la arteria pulmonar ( 32 milímetros). No se observa linfonodos mediastínicos aumentados de tamaño. Nódulo tiroideo hipodenso de 8 mm diámetro en el lóbulo izquierdo
Impresión: Nódulos pulmonares estables en tamaño. Nódulo tiroideo izquierdo, sin cambios. Leve dilatación del tronco de la arteria pulmonar